TOMOGRAFÍA COMPUTADA DE TÓRAX
DESCRIPCIÓN DE HALLAZGOS: Árbol traqueo bronquial principal permeable. No se observan imágenes de condensación, derrame pleural ni neumotórax. En particular no se observan lesiones nodulares sólidas mayores de 4 mm. Grandes vasos mediastínicos de calibre y trayecto normal. La aorta ascendente mide 26 mm y el tronco de la arteria pulmonar 20 mm. Fina calcificación en la raíz aórtica. Corazón de tamaño normal. Pericardio sin alteraciones. Calcificaciones de arterias coronarias No se observan linfonodos mediastínicos aumentados de tamaño. Linfonodo hiliar derecho de 8 mm, sin cambios, inespecífico. Linfonodos hiliares izquierdos parcialmente calcificados. Esqueleto óseo torácico sin lesiones Destructivas.
IMPRESIÓN DIAGNÓSTICA: Examen sin evidencias de diseminación secundaria y sin cambios significativos.